Informe de TC de tórax
Hallazgos: Tráquea y bronquios principales permeables. No se identifican focos de condensación. Nódulo calcificado de 3 mm localizado en el segmento apical del lóbulo superior derecho, de características benignas. Engrosamiento septal bilateral, mayor en las bases. Retículo periférico bilateral, difuso. Escasas bronquiolectasias por tracción bibasales. Patrón mosaico bilateral, mayor en el lóbulo superior derecho. Trazas de enfisema centrolobulillar. No se identifica derrame pleural ni pericárdico. Corazón aumentado de tamaño. Grandes vasos mediastínicos permeables y de calibre conservado. Ateromatosis mixta aórtica y de vasos supraaórticos, con placas irregulares. No se identifican linfonodos mediastínicos, hiliares ni axilares aumentadas de tamaño. Catéter venoso central subclavio con extremo distal yugular derecho. Glándula tiroides aumentada de tamaño. Rasgo de fractura consolidada en el 8° arco costal posterior derecho.
Impresión: Signos de enfermedad pulmonar intersticial con patrón indeterminado para UIP. Cardiomegalia. Enfisema pulmonar. Ateromatosis aórtica de la fase supraaórticos. Bocio difuso.